Informe de TC de tórax

Descripción de hallazgos:
Árbol traqueo-bronquial principal permeable. 3 nódulos pulmonares, 2 en el segmento apicoposterior del lóbulo superior izquierdo de 6 mm (imagen 52) y 3 mm (imagen 65) y uno de 3 mm en lóbulo medio de 3 mm (imagen 127). Tenues opacidades en vidrio esmerilado en língula, lóbulo inferior izquierdo, lóbulo medio y lóbulo superior izquierdo, de mayor representación en este último. Superficies pleurales y pericardio sin alteraciones. Corazón de tamaño normal. Grandes vasos mediastínicos de trayecto y calibre normales. No se observan linfonodos mediastínicos aumentados de tamaño. Leve aumento de la densidad del tejido adiposo del mediastino anterior, inespecífico. Adenopatías axilares y retropectorales bilaterales y adenopatías supraclaviculares a derecha, de hasta 25 mm. Esqueleto torácico sin lesiones traumáticas ni infiltrativas evidentes.

Impresión:
Tenues opacidades en vidrio esmerilado bilaterales, que pueden tener un origen inflamatorio-infeccioso. Se sugiere controlar. Pequeños nódulos pulmonares bilaterales, inespecíficos. Adenopatías axilares y retropectorales bilaterales y adenopatías supraclaviculares a derecha.